Informe de TC de tórax
Hallazgos: Aorta torácica de calibre y trayecto conservados en todos sus segmentos. Tronco de la arteria pulmonar de 21 mm de diámetro. Corazón de tamaño normal. Hipertrofia ventricular izquierda. Linfonodos mediastínicos de tamaño normal. Superficies pleurales y pericardio sin alteraciones. No se observa derrame pleural. Árbol traqueo-bronquial principal permeable. No se observan imágenes de condensación ni nódulos sospechosos. Atelectasia subsegmentaria lingular. Esqueleto torácico sin lesiones de aspecto agresivo. Leve espondilosis dorsal. Pequeñas lesiones hipodensas en los segmentos hepáticos VIII y VI, de hasta 5 mm, probablemente quísticas. Discreto engrosamiento parietal vesicular, sin sobredistensión ni cambios inflamatorios circundantes.
Impresión: Examen sin evidencia de síndrome aórtico agudo. Leve espondilosis dorsal. Pequeñas lesiones hipodensas hepáticas, probablemente quísticas. Discreto engrosamiento parietal vesicular, inespecífico.